Tomografía computada de tórax

Hallazgos:
Tubo endotraqueal con extremo distal a 29 mm de la carina. Árbol traqueo bronquial principal permeable. No se observa focos de condensación. Atelectasias subsegmentarias basales posteriores a izquierda. Nódulo de 6 mm en segmento anterior del lóbulo superior izquierdo. Nódulos en segmento apical lóbulo superior derecho de 3 mm (imagen 121) y de 2 mm (imagen 78). Superficies pleurales y pericardio sin alteraciones. Corazón de tamaño normal. Grandes vasos mediastínicos de calibre y trayecto habituales. No se identifica tejido tímico ni nódulos en el mediastino anterior. No se observa linfonodos aumentados de tamaño. Esqueleto torácico sin lesiones infiltrativas. Tiroides aumentada de tamaño. Sonda enteral con extremo distal en cuerpo gástrico. Catéter central derecho con extremo distal en vena cava superior. Vesícula biliar parcialmente visualizada, se observa sobredistendida, sin alteraciones del tejido adiposo adyacente.

Impresión:
Atelectasias subsegmentarias basales posteriores izquierdas. Pequeños nódulos pulmonares de naturaleza indeterminada. Bocio difuso.